Tomografía computada de tórax
Hallazgos: Aorta de calibre y trayecto normal. No se identifican imágenes de disección, hematomas intramurales o úlceras penetrantes. Troncos supraaórticos permeables y de calibre normal, como variante anatómica la arteria vertebral izquierda nace del arco aórtico. Tronco de la arteria pulmonar permeable, mide 17 mm. Corazón de tamaño normal. Pericardio fino. Tráquea y bronquios principales permeables. Nódulo sólido de 4 mm en el segmento superior del lóbulo inferior derecho. No se observa nódulos sospechosos. Vidrio esmerilado subpleural en segmento lateral del lóbulo medio, en segmento anterior del lóbulo inferior derecho, en la língula y en senos costofrénicos posteriores, posiblemente hipoventilatorio. No se observan focos de condensación. Superficies pleurales sin alteraciones. No se observan linfonodos aumentados de tamaño. Leve acuñamiento anterior del cuerpo vertebral de T12. Nódulo subcutáneo superficial de baja densidad, bien delimitado, sin alteraciones del tejido circundante, de 16 mm torácico anterior derecho bajo inespecífico.
Impresión diagnóstica: Sin evidencias de lesión aórtica aguda.